TC de tórax
Descripción de hallazgos: Aorta de calibre normal. Mide 2,3 a nivel de anillo, 2,7 cm en el segmento sinusal, 2,3 en la union sinotubular, 2,6 cm en el tercio medio de la aorta ascendente y 2,6 cm previo a la emergencia del tronco arterial braquiocefálico. Calcificaciones en el plano de la válvula aortica. No se observa placas calcificados en aorta ascendente y arco aórtico. Numerosas calcificaciones parietales a nivel de la aorta descendente y arterias coronarias. Nodulo de 5 mm de diámetro en el segmento medial del lóbulo medio. No se observa derrame pleural. No se observa linfonodos mediastínicos aumentados de tamaño. Corazón de tamaño normal. Árbol tráqueo-bronquial principal permeable.
Impresión: Calcificaciones de la válvula aórtica. Ateromatosis calcica comprometiendo aorta descendente y arterias coronarias. Nódulo pulmonar de naturaleza indeterminada